INFORME DE TC DE TÓRAX
ANTECEDENTES: Nódulos pulmonares.
HALLAZGOS: Tráquea y bronquios permeables. Dilatación bronquial cilíndrica basal bilateral. Leve enfisema pulmonar sin cambios. Persisten los nódulos pulmonares bilaterales sin cambios significativos al comparar con estudio previo, el mayor de ellos se ubica en el lóbulo inferior izquierdo, mide 10 mm. No se observa aparición de otros nódulos. No se observan focos de condensación. Aorta torácica y arteria pulmonar de calibre conservado. Placas de calcio en la pared aórtica y arterias coronarias. Corazón de tamaño normal. No se observan adenopatías hiliares o mediastínicas. Estructura ósea sin lesiones destructivas o infiltrativas.
IMPRESIÓN DIAGNÓSTICA: Nódulos pulmonares sin cambios al comparar con estudio anterior. Leve enfisema pulmonar Bronquiectasias cilíndricas basales. Aterosclerosis aórtica y coronaria.